INFORME DE TC DE TÓRAX

DESCRIPCIÓN DE HALLAZGOS:
Arbol traqueobronquial principal permeable. Bandas atelectásicas en ambas bases pulmonares. No se observan linfonodos mediastínicos aumentados de tamaño. Las estructuras vasculares mediastínicas no presentan alteraciones. Cámaras cardiacas de tamaño normal. No se observa derrame pleural. No se observa derrame pericárdico. Catéter de quimioterapia con su extremo distal en vena cava superior.